HALLAZGOS: Árbol traqueo-bronquial principal permeable. No se observa imágenes de condensación. Múltiples nódulos pulmonares sólidos bilaterales, todos han aumentado de tamaño, algunos han cavitado y han perdido su componente en vidrio esmerilado; los de mayor tamaño a derecha ubicado en el segmento basal anterior del lóbulo inferior derecho de 20 mm (Imagen 199, antes medía 14 mm) y a izquierda en el segmento lingular superior, de 19 mm (Imagen 137), que antes media 14 mm y en segmento basal anteromedial del lóbulo inferior izquierdo de 16 mm (Imagen 233), antes medía 14 mm. Superficies pleurales y pericardio sin alteraciones. Corazón de tamaño normal. Grandes vasos mediastínicos de trayecto y calibre normales. No se observa linfonodos mediastínicos aumentados de tamaño. Esqueleto torácico sin lesiones traumáticas ni infiltrativas. Reservorio en el hemitórax derecho con catéter con extremo distal en vena cava superior.
IMPRESIÓN: Aumento de tamaño los nódulos pulmonares sólidos bilaterales, compatibles con metástasis de primario conocido.